Informe de TC de tórax
Descripción de hallazgos: Árbol tráqueo bronquial principal permeable. No se observan imágenes de condensación. No se demostró nódulos pulmonares sospechosos, escasas imágenes de impactación mucosa bronquial. Tenues opacidades reticulares mayores a derecha, inespecíficas. Superficies pleurales y pericardio sin alteraciones. Corazón de tamaño normal. Grandes vasos mediastínicos de calibre y trayecto conservados. Esqueleto torácico sin lesiones traumáticas ni destructivas. Lesión focal hipodensa del segmento II hepático, que corresponde a quiste simple. Quiste renal derecho de 18 mm.
Impresión: Examen sin evidencias de diseminación torácica.